Descripción de hallazgos: Examen con limitaciones técnicas por condiciones de la paciente. Árbol tráqueo-bronquial principal permeable, con paredes difusamente calcificadas. Grandes vasos mediastínicos de trayecto y calibre normal. Pulmones hipoinsuflados. No se observa imágenes de congestión pulmonar. Extenso derrame pleural derecho que desplaza el mediastino hacia contralateral. Condensación y atelectasia pasiva del lóbulo inferior derecho. Foco de condensación en el lóbulo medio. Derrame pleural laminar izquierdo. No se observa linfonodos mediastínicos aumentados de tamaño. Corazón aumentado de tamaño. Ateromatosis aórtica y coronaria.
Impresión diagnóstica: Derrame pleural bilateral, extenso a derecha y laminar a izquierda. Condensación y atelectasia pasiva del lóbulo inferior derecho. Condensación del lóbulo medio con casi nulo componente atelectásico por lo que posiblemente corresponde a neumonía.